Hallazgos:
Árbol tráqueo-bronquial principal permeable. Grandes vasos mediastínicos de trayecto y calibre normal, con placas cálcicas parietales en aorta y vasos supra aórticos. Desaparición de la colección mediastínica, Se han retirado la mayoría de las suturas de esternotomía, solo persistiendo dos que impresionan indemnes, una en el margen craneal en manubrio esternal y otra caudal en tercio distal del cuerpo esternal y proceso xifoides. Los bordes de la esternotomía se observan escleróticos, sin signos evidentes de consolidación. En este control no se observan burbujas de gas en la esponjosa, que sugieran compromiso infeccioso agudo. Leve enfisema paraseptal. Enfermedad pulmonar intersticial caracterizada por opacidades reticulares bilaterales con signos de fibrosis determinada por bronquiectasias de tracción y panal, sin cambios significativos en comparación a examen previo. No se observa derrame pleural ni linfonodos mediastínicos aumentados de tamaño. Corazón de tamaño normal. Placas de ateroma calcificadas en arterias coronarias. Nódulo tiroídeo izquierdo, sin cambios. Incidentalmente en cortes abdominales se observa lesión hipodensa renal izquierda, de aspecto quístico y colelitiasis.

Impresión diagnóstica:
Desaparición de la colección mediastínica. Sin evidencias actuales de cuadro infeccioso agudo en relación a esternotomía. Enfermedad pulmonar intersticial con elementos de fibrosis, de patrón no consistente con UIP, sin cambios significativos. Enfisema paraseptal.